Hallazgos: Árbol tráqueo-bronquial principal permeable. Grandes vasos mediastínicos de trayecto y calibre normal. Pulmones bien insuflados, finas bandas atelectásicas basales. Opacidades mal definidas centrolobulillares en lóbulo inferior derecho. No se observa derrame pleural. No se observa linfonodos mediastínicos aumentados de tamaño. Corazón de tamaño normal.
Impresión: Opacidades mal definidas centrolobulillares en lóbulo inferior derecho que pueden estar en contexto de un cuadro inflamatorio infeccioso.